Informe de TC de tórax

Hallazgos:
Tráquea y vía aérea central permeables. Pulmones bien expandidos, sin opacidades patológicas. Mínimo neumotórax izquierdo. Drenaje pleural intercostal izquierdo con su extremo distal dirigido hacia el vértice, en relación con el mínimo neumotórax residual. Destaca la presencia de múltiples bulas subpleurales, de muy pequeño tamaño en el vértice pulmonar izquierdo, menores de 5 mm., a nivel del vértice pulmonar derecho se ve una bula de 14 mm. y otras de menor tamaño, también hay bulas subpleurales en el segmento superior del lóbulo inferior izquierdo, de 7 y 3 mm. Estructuras vasculares mediastínicas en línea media. Corazón de tamaño normal. Mínimo enfisema de las partes blandas del hemitórax izquierdo. No hay derrame pleural ni pericárdico.

Impresión diagnóstica:
Mínimo neumotórax residual izquierdo, drenaje pleural en posición normal. Bulas subpleurales en ambos vértices pleurales mayores a derecha, y en el segmento superior del lóbulo inferior izquierdo.